Tomografía computada de tórax
Hallazgos: Vía aérea principal permeable, con algunas secreciones en el lumen de la tráquea y bronquios fuentes. Leve dilatación bronquiolar en los lóbulos superiores. Se ha resuelto el foco condensación que comprometía principalmente el segmento basal posterior del lóbulo inferior derecho, persistiendo algunas finas bandas parenquimatosas y tenues vidrio esmerilado peribroncovascular en dicho lóbulo, de aspecto residual. Imágenes lineales y opacidad nodular periférica peribroncovascular del segmento anterior del lóbulo superior derecho (imagen 149), que ha permanecido estable desde 2011. Pequeños nódulos pulmonares bilaterales, sin cambios en número y tamaño, de hasta 4 mm, varios de ellos impresionan corresponder a impactaciones mucosas de la vía aérea distal. Atelectasia en banda en el segmento medial del lóbulo medio. Moderado enfisema pulmonar paraseptal y centrolobulillar. No se observa derrame pleural. Pequeñas placas pleurales calcificadas bilaterales en los lóbulos superiores. Grandes vasos mediastínicos permeables. Calcificaciones parietales aórticas. Dilatación de la raíz aórtica en la porción sinusal, donde alcanza 43 mm. Calcificaciones del plano valvular aórtico. Corazón de tamaño normal. Calcificaciones coronarias. No se observa derrame pericárdico. Linfonodos mediastínicos de tamaño normal, algunos calcificados en la región subcarinal. Signos de esófago - entero anastomosis. Esqueleto torácico sin lesiones destructivas.
Impresión: Resolución de la condensación del lóbulo inferior derecho. Opacidad nodular de lóbulo superior derecho y pequeños nódulos pulmonares bilaterales estables en tamaño y número. Dilatación de la raíz aórtica, estable. Ateromatosis aortocoronaria. Moderado enfisema pulmonar.